Tomografía computada de tórax
Hallazgos: Árbol traqueo-bronquial principal permeable. No se observa imágenes de condensación. Nódulo en el segmento apical del lóbulo superior derecho de 6 mm (imagen 62), similar a estudio previo. Nódulo del segmento medial lóbulo medio de 4 mm, sin cambios (imagen 116). Nódulo de 4 mm paracisural izquierdo (imagen 147), estable. No han aparecido nuevos nódulos. Superficies pleurales y pericardio sin alteraciones. Corazón de tamaño normal. Ateromatosis cálcica coronaria. Grandes vasos mediastínicos de trayecto y calibre normales. Placa de ateroma cálcica marginal en la aorta descendente. No se observa adenopatías axilares, mediastínicas ni hilares. Pequeña hernia hiatal por deslizamiento. Esqueleto torácico sin lesiones traumáticas ni infiltrativas evidentes. Dos imágenes redondeadas hipodensas en parénquima esplénico, parcialmente caracterizables en este estudio no contrastado, sin variación significativa de tamaño respecto al previo.
Impresión: Nódulos pulmonares bilaterales, estables. Ateromatosis aortocoronaria. Lesiones focales esplénicas sin variación significativa de su tamaño.